INFORME DE TC DE TÓRAX

HALLAZGOS:
Árbol traqueo bronquial principal permeable, con algunas secreciones traqueales subglóticas. Tubo endotraqueal a 2 cm de la carina. Focos de condensación y vidrio esmerilado, centrales, bilaterales, parahiliares, principalmente hacia el lóbulo superior derecho, con distribución en “alas de mariposa”. Derrame pleural bilateral, mayor a la izquierda, con atelectasias pasivas basales asociadas. Corazón de tamaño normal. Grandes vasos mediastínicos de calibre y trayecto conservados. Tronco de la arteria pulmonar mide 29 mm. Ateromas calcificados de pared aórtica. Adenopatía paratraqueal derecha y subaórtica. Esqueleto torácico sin lesiones. Catéter venoso subclavio con extremo distal en la vena cava superior con trombo pericateter a nivel yugular de 8 mm. Sonda enteral con extremo distal en estómago.

IMPRESIÓN DIAGNÓSTICA:
Patron de relleno alveolar bilateral y simetrico, plantea distress y edema no cardiogenico. Derrame pleural y atelectasias bilaterales. Trombo pericateter yugular derecho.